Hallazgos:
Vía aérea principal permeable. Derrame pleural izquierdo moderado, no loculado, con densidad de agua y leve a derecha. Atelectasia parcial de los lóbulos inferiores. No se observa condensaciones, neumotórax ni nódulos pulmonares de carácter sospechoso. Grandes vasos mediastínicos permeables. Catéter yugular derecho con extremo distal en vena cava superior. Calcificaciones parietales de la aorta. Corazón de tamaño levemente aumentado. Sin lesiones óseas de carácter agresivo. No se observaron adenopatías por criterio tamaño.

Impresión:
Derrame pleural bilateral mayor a izquierda.